TC de tórax

Hallazgos:
Vía aérea principal permeable. No se observa focos de condensación. Ascenso de la cúpula frénica derecha y atelectasia parcial del lóbulo medio. No se observa nódulos pulmonares, tampoco derrame pleural. Grandes vasos mediastínicos de calibre conservado. Corazón de tamaño normal. Calcificaciones coronarias. No se observa derrame pericárdico. No se identificaron adenopatías. Sin lesiones óseas de carácter agresivo.

Impresión:
Ateromatosis coronaria. Atelectasia parcial del lóbulo medio.